Tomografía computada de tórax
Hallazgos: Pulmones hipoinsuflados. Derrame pleural bilateral asociado a condensación y disminución de volumen en ambos lóbulos inferiores. No se observan signos de loculación del derrame ni engrosamiento pleural. En el resto del parénquima pulmonar no se visualizan alteraciones. Grandes vasos de configuración y calibre conservado. Corazón de tamaño normal. No se observan linfonodos hiliares o mediastínicos aumentados de tamaño.
Impresión diagnóstica: Derrame pleural bilateral asociado a condensación basal.